Tomografía computada de tórax

Hallazgos:
Vía aérea principal permeable. No se observa focos de condensación. Trazas de enfisema pulmonar centrolobulillar. Nódulos sólidos pulmonares bilaterales de distribución aleatoria, de distintos tamaños y predominio basal, el mayor en el segmento medial del lóbulo medio de 29 mm, impronta la aurícula derecha, sin un plano de clivaje adiposo definido. Ascenso del hemidiafragma derecho. Grandes vasos mediastínicos permeables y de calibre conservado. Corazón de tamaño normal, no se observa derrame pericárdico. Tampoco derrame pleural. Linfonodos cervicales inferiores, mediastínicos e hiliares bilaterales aumentados de tamaño, el mayor subaórtico de 29 mm, este último comprime la vena pulmonar superior. Grandes masas de partes blandas en la parrilla costal bilateral y en el cuerpo del esternón, que determinan osteolisis adyacente y se extienden al plano muscular, la mayor en la base izquierda de 7.2 cm. La masa paravertebral basal derecha se extiende al canal raquídeo en aproximadamente un 50% de su diámetro. Masas en los músculos paravertebrales de la región dorsolumbar derecha. Lesión osteolítica en el aspecto inferior del cuerpo vertebral T11, de aspecto agresivo. Engrosamiento de la pared del esófago distal y várices periesofágicas.

Impresión:
Nódulos pulmonares bilaterales, adenopatías cervicales, hiliares y mediastínicas, lesión osteolítica vertebral y masas de partes blandas de la pared torácica, una de ellas con extensión al canal raquídeo, según lo descrito, compatibles con diseminación secundaria.